Hallazgos: Vía aérea principal permeable. Pulmones adecuadamente insuflados. No se observa focos de condensación. La opacidad pulmonar focal peribroncovascular del segmento basal lateral del lóbulo inferior izquierdo se mantiene de similar tamaño, pero ha disminuido de densidad, mide en 27 x 12 mm. Los restantes nódulos y opacidades nodulares bilaterales de distribución aleatoria no presentan cambios significativos de tamaño ni densidad. Pequeños quistes aéreos de pared fina del lóbulo inferior derecho, inespecíficos y sin cambios. Superficies pleurales sin alteraciones. Corazón de tamaño normal, no se observa derrame pericárdico. Grandes vasos mediastínicos de calibre y trayecto conservados. No se identifican linfonodos mediastínicos mayores de 10 mm. Esqueleto torácico sin lesiones agresivas. Reservorio de quimioterapia pectoral subcutáneo derecho, con extremo de catéter en vena cava superior.
Impresión: Disminución de densidad de la opacidad pulmonar focal del lóbulo inferior izquierdo, de similar tamaño. Resto del estudio sin cambios significativos.